TOMOGRAFÍA COMPUTADA DE TÓRAX

HALLAZGOS:
Examen técnicamente limitado por severo artefacto de movimiento, especialmente hacia las bases. Sin embargo, existe buena opacificación de la arteria pulmonar y sus ramas principales y segmentarias donde no se observan defectos de llene en el árbol arterial pulmonar compatibles con trombos. Tronco de la arteria pulmonar aumentado de calibre, mide 29 mm de diámetro. Cardiomegalia, principalmente a expensas de cámaras derechas. Leve derrame pericárdico. Neumomediastino. Restantes grandes vasos mediastínicos de calibre normal, con trayecto elongado. Ateromatosis calcificada de aorta y vasos supraaorticos. Calcificaciones vasculares en plano valvular mitral y aórtico. Adenopatías paratraqueales bilaterales de hasta 10 mm de eje menor. Linfonodo subcarinal calcificado. Leve derrame pleural bilateral, con componente cisural a ambos lados. Árbol traqueo-bronquial principal permeable, con engrosamiento de las paredes y bronquiectasias cilíndricas y bronquiolectasias bilaterales. Extensas opacidades en vidrio esmerilado, con engrosamiento septal y retículo intralobulillar de predominio subpleural y hacia las bases. Esto se intercala con áreas de atrapamiento aéreo bilaterales. No se observa panal. No hay sin imágenes de condensación ni se logran identificar nódulos sospechosos. Esqueleto torácico sin lesiones traumáticas ni infiltrativas evidentes.

IMPRESIÓN:
Examen sin evidencias de tromboembolismo pulmonar de ramas principales y segmentarias. Enfermedad pulmonar difusa con elementos de fibrosis, inconsistente con UIP. Considerar alveolitis extrínseca dentro de los diagnósticos diferenciales. Neumomediastino. Escaso neumotorax derecho. Leve derrame pleural bilateral. Leve derrame pericárdico. Cardiomegalia y signos de hipertensión pulmonar. Adenopatías paratraqueales bilaterales, inespecíficas. Ateromatosis aortica.